TC DE TÓRAX

HALLAZGOS:
Se logra adecuado contraste a nivel de arteria pulmonar y ramas segmentarias. No se observan defectos de llene sugerentes de trombos. Arteria pulmonar a nivel de la bifurcación de calibre normal. Cámaras cardiacas de tamaño normal, sin desviación de septo y con relación VD/VI menor a 1. Árbol tráqueo-bronquial principal permeable. Grandes vasos mediastínicos de trayecto y calibre normal. Pulmones bien insuflados. Múltiples nódulos con densidad de partes blandas, algúnos cavitados que confluyen a nivel bibasal. No se observa derrame pleural. No se observan linfonodos mediastínicos aumentados de tamaño. Cisura de la acigos como variante anatómica. Múltiples imágenes hipovasculares a nivel hepático, la mayor de las cuales se encuentra en el segmento VII-VIII que presenta zonas de calcificación. Esplenomegalia. Fractura costal parcialmente consolidada del 6º arco posterior izquierdo.

IMPRESIÓN:
Examen negativo para tromboembolismo pulmonar. Las Imágenes descritas a nivel pulmonar y hepático corresponden a implantes secundarios de primario conocido. Esplenomegalia.